Antecedentes: Neoplasia de mama izquierda.
Hallazgos: Vía aérea permeable de calibre normal. Parénquima sin focos de condensación. Nódulo subpleural de 5 mm en el lóbulo superior derecho (imagen 56). Nódulo de 3 mm en el lóbulo inferior derecho (imagen 179). Pleura normal. Aorta de trayecto y calibre conservado con normal. Arteria pulmonar de calibre normal. Corazón de tamaño normal. Linfonodos hiliares y mediastínicos dentro de límites normales, menores de 10 mm. Corazón normal. Esófago grosor conservado. Cambios degenerativos de columna dorsal. Aumento de densidad del tejido mamario izquierdo hacia los cuadrantes externos y aumento de grosor del plano cutáneo. Adenopatías axilares izquierdas de hasta 25 mm de diámetro mayor.
Impresión: Pequeños nódulos pulmonares derechos inespecíficos. Neoplasia de mama izquierda y adenopatías axilares.